TC de tórax

Descripción de hallazgos:
Se obtiene adecuado contraste de la arteria pulmonar y sus ramas lobares y segmentarias. No se identifican defectos de llene que sugieran tromboembolismo pulmonar. La arteria pulmonar presenta un diámetro de 29 mm previo a su bifurcación. Dilatación de la aorta ascendente, cuyo diámetro alcanza los 43 mm. El resto de la aorta se observa elongada, de adecuado calibre, con placas de ateroma cálcico. Corazón aumentado de tamaño, principalmente a expensas del ventrículo izquierdo. Marcapaso tricameral con sus electrodos ubicados en el ventrículo derecho, próximo a la válvula pulmonar, en la aurícula derecha y a través del seno coronario, en la vena interventricular posterior. Ateromatosis cálcica de arterias coronarias. Como variante anatómica se identifica una vena cava izquierda persistente que desemboca en el seno coronario, con ausencia de la vena braquiocefálica izquierda. No identifico linfonodos mediastínicos. Tráquea de adecuado calibre. Bronquios principales, en especial el izquierdo se observa parcialmente colapsado. Las ramas bronquiales presentan engrosamiento de sus paredes, con estrechamiento del lumen, en especial en ambas bases pulmonares. Bronquioectasias del segmento posterior del lóbulo inferior derecho y lóbulo medio. Densidad en vidrio esmerilado, con patrón de mosaico en especial en los lóbulos superiores. Engrosamiento del plano pleural, en su aspecto posterior derecho, asociado a gruesa calcificación, de aspecto residual.

Impresión:
Examen negativo para tromboembolismo pulmonar. El engrosamiento bronquiolar y el patrón en mosaico son sugerentes de enfermedad de la vía aérea pequeña ¿bronquiolitis constrictiva? Bronquiomalacia con significativa disminución del calibre del bronquio principal izquierdo. Cardiomegalia a expensas del ventrículo izquierdo. Ateromatosis cálcica de arterias coronarias. Dilatación de aorta ascendente.